TC de tórax

Antecedentes:
Cáncer de colon. Se cuenta con examen de octubre de 2017.

Descripción de hallazgos:
Tráquea y bronquios fuentes permeables. Bronquiectasias cilíndricas y disminución de volumen del segmento apicoposterior de lóbulo superior izquierdo. No se observa focos de condensación ni nódulos de carácter sospechoso. Pequeño nódulo calcificado apical derecho, benigno. No se observa derrame pleural. Superficie pleural sin alteraciones. Grandes vasos del mediastino permeables y de calibre normal. Escasas placas de ateroma hipodensas parietales en la aorta. Corazón de tamaño normal. No se observa derrame pericárdico. Reservorio de quimioterapia subcutáneo pectoral izquierdo, con extremo distal de catéter en vena cava superior. Un segmento de la vena innominada presenta menor calibre y se asocia a algunas colaterales mediastínicas superiores, posiblemente como secuela de trombosis. No se observa adenopatías. Esqueleto torácico sin lesiones infiltrativas.

Impresión:
Sin evidencia de diseminación secundaria. Cambios cicatriciales en lóbulo superior izquierdo. Mínima ateromatosis aórtica.